Descripción de hallazgos:
Tráquea y bronquios permeables, de calibre conservado. Derrame pleural bilateral simétrico, leve a moderado, sin signos de tabicación. Leve atelectasia del lóbulos inferiores asociado al derrame. Focos de aumento de atenuación en vidrio esmerilado y retículo intralobulillar de distribución central, peribroncovascular de preferencia en lóbulos superior , que en el contexto clínico impresionan corresponder a edema pulmonar. No se observan nódulos sospechosos. Grandes vasos del mediastino de trayecto y calibre conservado. Placas de calcio a la pared aórtica de, troncos supraaórticos y arterias coronarias. Corazón aumentado de tamaño a expensas de las cavidades izquierdas. Calcificaciones en el anillo valvular mitral. No se observan linfonodos hiliares o mediastínicos aumentados de tamaño. Pequeña hernia hiatal por deslizamiento. No se identifican lesiones óseas.

Impresión diagnóstica:
Examen sin hallazgos sugerentes de una enfermedad pulmonar intersticial difusa. Signos de edema pulmonar. Derrame pleural bilateral leve a moderado. Cardiomegalia. Aterosclerosis aórtica y coronaria.